TC de tórax

Hallazgos:
Árbol traqueo-bronquial principal permeable. Pequeñas opacidades nodulares mal definadas en vidrio esmerilado de distribución predominante basal y en lóbulo medio. Engrosamiento septal basal derecho. Algunas bronquiolectasias en lóbulo medio y segmento basal posterior derecho, una de ellas quística. No se observan imágenes de condensación ni nódulos sospechosos. Superficies pleurales sin alteraciones. Leve derrame pericárdico. Corazón de tamaño normal. Calcificaciones del anillo valvular mitral y aórtico. Grandes vasos mediastínicos de trayecto normal. La arteria pulmonar mide 31 mm. Ateromatosis aórtica. No se observan linfonodos mediastínicos aumentados de tamaño. Múltiples linfonodos calcificados hiliares y paratraqueales superiores e inferiores derechos. Hernia diafragmática posterior derecha conteniendo tejido adiposo. Esqueleto torácico sin lesiones traumáticas ni infiltrativas evidentes. Cambios postquirúrgicos en pared torácica derecha. Granulomas calcificados hepáticos y esplénicos.

Impresión:
Bronquiectasias de predominio derecho. Leves cambios inflamatorios de la vía aérea pequeña. Ateromatosis aórtica.